Descripción de hallazgos: Traquea y bronquios principales permeables. Campos pulmonares bien expandidos. No hay condensaciones. No hay signos de enfermedad de vía aérea pequeña. No se observa derrame pleural. Corazón de tamaño normal. No hay derrame pericardio. Arteria pulmonar permeable, de diámetro normal mide 2,1 cm. No se identifican defectos de llene en ramas de arteria pulmonar. No se identifican linfonodos mediastínicos aumentados de tamaño.
Impresión: Examen sin alteraciones evidentes.